Tomografía computada de tórax

Descripción de hallazgos:
Árbol tráqueo bronquial principal permeable. Pulmones adecuadamente insuflados, sin imágenes de condensación. Nódulos sólidos en el lóbulo superior derecho, de 5 mm (imagen 5 en prono), de 4 mm (imagen 126); en el pulmón izquierdo en el lóbulo superior también existe un nódulo sólido de 4 mm (imagen 120). Superficies pleurales y pericardio sin alteraciones. Corazón de tamaño normal. Grandes vasos mediastínicos de trayecto y calibre normales. No se observa linfonodos mediastínicos aumentados de tamaño. Esqueleto torácico sin lesiones traumáticas ni infiltrativas evidentes.

Impresión diagnóstica:
Pequeños nódulos pulmonares inespecíficos.